TC de tórax

Descripción de hallazgos:
Tráquea y bronquios principales de calibre conservado, con mínimo contenido mucoso. Parénquima pulmonar sin focos de condensación. Pequeños nódulos sólidos entre 2 y 4 mm en lóbulo superior derecho (imágenes 93, 95,113, y 146) y en lóbulo superior izquierdo (imagen 50). Dilatación bronquial focal periférica en segmento superior de lóbulo inferior derecho, con opacidad nodular peribronquial de 9 mm. También pudiera corresponder a un nódulo cavitado aunque parece menos probable. No se observa derrame pleural. No identifico adenopatías hiliares, mediastínicas ni axilares. Linfonodos retrocrurales derechos de hasta 6 mm de diámetro menor. Aorta torácica de calibre conservado, con gruesas placas calcificadas, siendo mayores en el cayado y en los segmento visibles infradiafragmáticos. Tronco de la arteria pulmonar de calibre normal. Corazón de tamaño normal, no se identifica derrame pericárdico. Calcificaciones coronarias. Marcapasos ubicado en las partes blandas de la región pectoral izquierda, con dos electrodos en aurícula y en VD. Esqueleto óseo evaluado sin lesiones infiltrativas evidentes. En las imágenes disponibles del abdomen se aprecia mayor dilatación de la vía biliar intrahepática respecto a estudio previo del 27/11/2019. Persiste el engrosamiento del fondo vesicular.

Impresión:
Nódulos pulmonares de aspecto indeterminado, con uno de ellos peribronquial de mayor tamaño o que también puede corresponder a un nódulo cavitado. Se sugiere control. Ateromatosis aórtica y coronaria.